HALLAZGOS: Árbol traqueo-bronquial principal permeable. Pequeños focos de condensación y opacidades en vidrio esmerilado, de distribución periférica en todos los lóbulos, en una extensión menor al 25% del parénquima pulmonar. No se observan nódulos sospechosos. Atelectasias subsegmentarias bibasales. Leve derrame pleural bilateral, mayor a derecha. Corazón aumentado de tamaño a expensas de las cámaras derechas. No se observa derrame pericárdico. Tronco de la arteria pulmonar aumentado de calibre, mide 38 mm. Restantes grandes vasos mediastínicos de trayecto y calibre normales. Acentuada dilatación de los vasos subclavios izquierdos, lo que puede estar relacionado con fístula en extremidad superior. Catéter venoso central yugular derecho con el extremo distal en la vena cava superior. Adenopatía paratraqueal inferior derecha de 12 mm. Aumento difuso de la densidad ósea, con predominio del esqueleto axial. Lesiones osteolíticas en arcos costales posteriores izquierdos. Edema de las partes blandas de la pared torácica bilateral. Pequeños nódulos tiroideos hipodensos bilaterales.
IMPRESIÓN DIAGNÓSTICA: Focos de condensación y vidrio esmerilado bilaterales, de probable origen inflamatorio, por su distribución, considerar covid 19. Derrame pleural leve bilateral, mayor a derecha. Signos de hipertensión pulmonar. Adenopatía patatraqueal derecha, inespecífica. Signos de osteodistrofia renal, con lesiones osteolíticas vertebrales izquierdas que pueden corresponder a tumores pardos. Pequeños nódulos tiroideos.